Tomografía computada de tórax

Hallazgos:
Aorta torácica permeable y de calibre conservado, con algunas placas de ateroma parietales parcialmente calcificadas. No se observa flap de disección. Orígenes de los troncos supraaórticos permeables, con placa de ateroma de superficie irregular en la arteria subclavia izquierda que compromete aproximadamente un 50% del diámetro del lumen. Tronco celiaco, arteria mesentérica superior y arterias renales permeables a nivel del origen. Tronco de la arteria pulmonar de calibre normal. No se observa defectos de llene sugerente de trombos en las ramas arteriales pulmonares principales. Corazón de tamaño normal. Calcificaciones en arterias coronarias. Linfonodos mediastínicos de tamaño normal. Vía aérea principal permeable. No se observa focos de condensación. Pequeño nódulo pulmonar cavitado de 4 mm en el segmento apical del lóbulo superior derecho y otras densidades nodulares en el mismo lóbulo menores de 4 mm. Tenue patrón de atenuación en mosaico en los lóbulos inferiores, inespecífico. Pequeños focos de engrosamiento pleural apicales bilaterales. Fenómenos atelectásicos en língula y lóbulos inferiores. No se observa derrame pleural ni neumotórax. Leve aumento difuso de tamaño de la glándula tiroides.

Impresión diagnóstica:
Pequeño nódulo cavitado pulmonar derecho de naturaleza indeterminada. Se sugiere controlar. Ateromatosis cálcica aórtica, de troncos supraaórticos y arterias coronarias según lo descrito.